Informe de TC de tórax
Hallazgos: Árbol tráqueo-bronquial principal permeable. Grandes vasos mediastínicos de trayecto y calibre normal. Ascenso diafragmático derecho. Atelectasia parcial de los segmentos basales anterior y lateral del lóbulo inferior derecho y lateral del lóbulo medio. Sin imágenes de condensación ni nódulos. No se observa derrame pleural. No se observa linfonodos mediastínicos aumentados de tamaño. Corazón de tamaño normal. No se observan lesione óseas de aspecto agresivo.
Impresión: Atelectasia parcial basal derecha.